TC DE TÓRAX

DESCRIPCIÓN DE HALLAZGOS:
Tráquea y bronquios permeables. Secreciones bronquiales. Bandas atelectásicas-cicatriciales basales bilaterales. No se observan focos de condensación. Pequeño nódulo de 3 mm basal izquierdo. No se observa derrame pleural. Grandes vasos del mediastino de trayecto y calibre conservado. Arterio-esclerosis aórtica y coronaria. No se observan adenopatías inguinales o mediastínicas. Adenopatías axilares bilaterales, de hasta 23 mm de diámetro. En las estructura ósea destacan numerosas lesiones óseas escleróticas nodulares de hasta 12 mm en columna, esternón, costilla y cinturas escapulares.

IMPRESIÓN:
Adenopatías axilares bilaterales. Nódulos escleróticos óseos bilaterales con aspecto de implantes secundarios.